Tomografía computada de tórax

Hallazgos:
Árbol tráqueo-bronquial principal permeable. Pulmones bien insuflados, sin sombras de condensación. Nódulo de 2 mm en el segmento apical de lóbulo superior derecho. Nódulo de 3 mm en el segmento anterior de lóbulo superior derecho Nódulo de 1 mm en relación a la cisura menor. Nódulo de 4 mm en el segmento posterior del lóbulo inferior izquierdo. Nódulo de 2 mm en el segmento superior del lóbulo inferior izquierdo. Nódulo de 1 mm en el segmento lateral del lóbulo inferior izquierdo. No se observa derrame pleural. No se observa linfonodos mediastínicos aumentados de tamaño. Corazón aumentado de tamaño. Grandes vasos mediastínicos de trayecto y calibre normal. Calcificaciones parietales en tronco braquioceálico derecho y aórticas. Nódulos tiroides bilaterales.

Impresión diagnóstica:
Nódulos pulmonares de aspecto indeterminado. Nódulos tiroides bilaterales que se sugieren caracterizar mejor con ecografía tiroídea.